Informe de TC de tórax

Hallazgos:
Línea venosa yugular izquierda con su extremo distal en aurícula derecha. Sonda transesofágica avanzada hasta abdomen. Derrame pleural derecho de moderada cuantía, con material hiperdenso adosado a la superficie pleural (antecedente de pleurodesis) Derrame pleural laminar a izquierda. Bandas atelectásicas en la base izquierda. No se observa neumotórax. Se observa una imagen nodular de contorno irregular de 1.2 cm de diámetro en el lóbulo superior derecho, sin cambios significativos, con respecto a tomografía previa. Acentuado enfisema subcutáneo en la pared torácica. Arbol traqueo bronquial principal permeable. No se observan linfonodos mediastínicos aumentados de tamaño.